Informe de TC de tórax

Descripción de hallazgos:
Árbol traqueo-bronquial principal permeable. Leve engrosamiento bilateral de las paredes bronquiales. Lobectomía inferior derecha, con disminución de calibre y bordes irregulares del bronquio intermedio distal. Enfisema paraseptal y centrolobulillar bilateral, de predominio en lóbulos superiores, con algunas bulas en segmentos apicales, língula y segmentos basales del LII. Bandas parenquimatosas densas basales posteriores en el lóbulo inferior izquierdo, con densidad lineal sugerente de material de sutura. No se observan imágenes de condensación. Pequeños nódulos pulmonares bilaterales inespecíficos, todos menores de 4 mm (imagen 72, 81, 105, 191 a derecha, imagen 29, 49, 54 a izquierda). Superficies pleurales sin alteraciones. Corazón de tamaño normal. Pericardio sin alteraciones. Calcificaciones coronarias. Grandes vasos mediastínicos de trayecto y calibre normales. No se visualiza la vena pulmonar inferior derecha. Calcificaciones parietales aórticas. Reservorio de QT en región pectoral derecha, con extremo distal en vena cava superior. No se observan linfonodos mediastínicos aumentados de tamaño. Esqueleto torácico sin lesiones.

Impresión:
Nódulos pulmonares bilaterales, inespecíficos. Enfisema pulmonar. Lobectomía inferior derecha. Ateromatosis cálcica aórtica y coronaria.